TOMOGRAFÍA COMPUTADA DE TÓRAX
DESCRIPCIÓN DE HALLAZGOS: Árbol traqueo-bronquial principal permeable. Pulmones adecuadamente insuflados, sin nódulos sospechosos evidentes. Múltiples pequeños focos parcheados de opacidades en vidrio esmerilado, algunos condensantes, de distribución periférica y peribroncovascular, que comprometen todos los segmentos pulmonares. Superficies pleurales y pericardio sin alteraciones. Corazón de tamaño normal. Grandes vasos mediastínicos de trayecto y calibre normales. Ateromatosis cálcica aórtica. Adenopatías subaórtica y subcarinales hasta 12 mm de diámetro, estas últimas parcialmente calcificadas. Esqueleto torácico sin lesiones infiltrativas ni traumáticas.
IMPRESIÓN: Hallazgos tomográficos altamente sugerentes de neumonía por COVID-19. Ateromatosis aórtica.